TC DE TÓRAX
DESCRIPCIÓN DE HALLAZGOS: Examen técnicamente adecuado, con buena opacificación de la arteria pulmonar y sus ramas principales. No se identifican defectos de llene categóricos hasta las ramas subsegmentarias de la arteria pulmonar. Tronco de la arteria pulmonar de 31 mm de diámetro. Cámaras cardiacas de tamaño conservado, con relación VD/VI < 1. Restantes grandes vasos mediastínicos de calibre normal. Prominencia de algunas de arterias bronquiales con origen en el arco aórtico, que miden hasta 2,5 mm. Arteria vertebral derecha filiforme, posiblemente hipoplásica. Adenopatías hiliares bilaterales y subcarinales, estas últimas de hasta 17 mm. No se observa derrame pleural ni pericárdico. Vía aérea principal permeable con engrosamiento bronquial difuso. Bronquiectasias cilíndricas, calcificaciones parenquimatosas y atelectasia cicatricial del segmento apicoposterior del lóbulo superior izquierdo. También se observan leve dilatación bronquial y bandas pleuroparenquimatosas apicales derechas, de aspecto residual. Lesión cavitada en el segmento superior del lóbulo inferior derecho de 54 mm, con ocupación parcial por contenido con densidad de partes blandas en porción declive, con el signo de la semiluna creciente. Imágenes de condensación y focos de relleno alveolar confluentes en segmentos basal posterior derecho y en segmentos basales antero medial y lateral del lóbulo inferior izquierdo. Múltiples nódulos centrolobulillares bilaterales en ambos campos pulmonares, algunos con disposición de árbol en brote. Nódulos cavitados de hasta 14 mm, a modo de ejemplo tres en el segmento basal anteromedial izquierdo y otro de menor tamaño en el segmento basal lateral derecho. Nódulo pulmonar de 18 mm en segmento superior del lóbulo inferior izquierdo. Esqueleto torácico sin lesiones de aspecto agresivo. Cambios degenerativos multisegmentarios de la columna dorsal.
IMPRESIÓN DIAGNÓSTICA: Examen sin evidencia de tromboembolismo pulmonar. Condensaciones, focos de relleno alveolar, numerosos nódulos pulmonares centrolobulillares, algunos cavitados y otros con disposición de árbol en brote, de probable origen infeccioso. Dada las características considerar TBC con signos de actividad. Lesión cavitada del segmento superior del LID, con imagen intracavitariasugerente de aspergiloma. Atelectasia cicatricial parcial y bronquiectasias del lóbulo superior izquierdo. Adenopatías hiliares y subcarinales. Dilatación tronco de la arteria pulmonar.